Informe de TC de tórax
Hallazgos: Examen técnicamente limitado, con buena opacificación de la arteria pulmonar y sus ramas izquierdas y en rango límite a derecha, en estas condiciones. No se observan defectos de llene en el árbol arterial pulmonar compatibles con trombos. Tronco de la arteria pulmonar de 23 mm de diámetro. Cámaras cardiacas de tamaño conservado, con relación VD/VI < 1. Grandes vasos mediastínicos sin alteraciones. No se observan linfonodos mediastínicos aumentados de tamaño. Superficies pleurales y pericardio sin alteraciones. Árbol traqueo-bronquial principal permeable. Pulmones adecuadamente insuflados, sin imágenes de condensación. Escasa cantidad de nódulos centrolobulillares asociado a densidades de árbol en brote y opacidades en vidrio esmerilado en el segmento ápicoposterior del lóbulo superior izquierdo. Banda atelectásica subsegmentaria en la língula. Esqueleto torácico sin lesiones.
Impresión diagnóstica: Examen sin evidencias de tromboembolismo pulmonar. Tenues opacidades en el LSI que sugieren bronquiolitis infecciosa.